Tomografía computada de tórax
Hallazgos: Árbol traqueobronquial principal permeable. No se observan focos de condensación. Se han resuelto los focos de vidrio esmerilado peribroncovasculares del lóbulo superior derecho. Resolución parcial de las opacidades de relleno del lóbulo medio, persistiendo algunos pequeños focos periféricos en el segmento lateral. Mayor expansión de ambos lóbulos inferiores, persistiendo algunas bandas atelectásicas subsegmentarias bibasales. La atelectasia crónica de la língula persiste sin cambios. Ya no se observa derrame pleural bilateral. Grandes vasos mediastínicos de calibre normal. Corazón de tamaño normal. No se observa derrame pericárdico. Las adenopatías paratraqueales derechas, actualmente han disminuido de tamaño. No se observan lesiones óseas de aspecto agresivo. Cambios degenerativos de columna dorsal. Se ha retirado catéter venoso central de inserción periférica izquierdo Defecto de llene parcial de 3 x 9 mm en la vena innominada, compatible con un trombo adosado a la pared.
Impresión: Se han resuelto los focos de vidrio esmerilado del lóbulo superior derecho, persistiendo algunas opacidades de relleno alveolar en lóbulo medio, también de menor cuantía. Resolución del derrame pleural bilateral. Imagen sugerente de trombo parcial en vena innominada.